TC de tórax
Descripción de hallazgos: Árbol traqueo bronquial principal permeable. Pequeño foco de relleno alveolar periférico en el segmento medial del lóbulo medio, de menor tamaño que en examen previo. Persiste nódulo de 3 mm en el segmento anterior del lóbulo superior izquierdo (imagen 45). Pequeñas bandas atelectásicas subsegmentarias bibasales y en língula. Superficies pleurales sin alteraciones. Corazón de tamaño normal. Pericardio sin alteraciones. Grandes vasos mediastínicos de trayecto y calibre conservado. No se identifican linfonodos mediastínicos aumentados de tamaño. Focos de mayor densidad en el aspecto anteroinferior del cuerpo vertebral de D10 y en arcos costales, sin cambios. Calcificación de 4 mm en músculos paravertebrales derechos a nivel de L1.
Impresión: Pequeño foco de condensación en lóbulo medio, de menor tamaño. Resto del examen sin variaciones.